Tomografía computada de tórax

Hallazgos:
Examen limitado por artefacto de movimiento y adquisición en espiración, en esta condiciones: Tráquea y bronquios principales permeables. Pulmones poco insuflados, con opacidad reticular periférica hacia lóbulos inferiores, sugerente de compromiso intersticial, sin panal. No observo foco de condensación ni masas pulmonares. Aorta y arteria pulmonar de calibre normales, calcificación severa arterias coronarias. Leve calcificación de la válvula aórtica. Corazón de tamaño normal. No observo derrame pleural ni derrame pericárdico. La estructura ósea no muestra evidencias de una lesión destructiva.

Impresión:
Alteración pulmonar intersticial inespecífica. Ateromatosis coronaria, incipiente esclerosis valvular aórtica.